Tomografía computada de tórax
Hallazgos: Árbol traqueo-bronquial principal permeable. Bronquiectasia cilíndrica en segmento anterior del lóbulo superior derecho. Han desaparecido nódulos en vidrio esmerilado bilaterales. Actualmente no se observa nódulo sólido en lóbulo superior izquierdo (imagen 32). Focos de relleno alveolar periféricos con broncograma aéreo en ambos vértices pulmonares, similar al estudio anterior. Persiste cambios actínicos periféricos en el lóbulo superior derecho y lóbulo medio. Superficies pleurales y pericardio sin alteraciones. Corazón de tamaño normal. Grandes vasos mediastínicos de trayecto y calibre normales. No se observan linfonodos mediastínicos aumentados de tamaño. Fractura antigua arco anterior quinta costilla derecha. Reservorio de quimioterapia en región pectoral derecha con extremo distal en vena cava superior.
Impresión: Examen sin hallazgos sugerentes de diseminación neoplásica en el tórax. Regresión de nódulos en vidrio esmerilado y nódulo solido izquierdo vistos en estudio previo. Signos de leve neumonitis actínica. Opacidades de ocupación del espacio aéreo en las regiones apicales que pueden corresponder a cambios fibrosos. Se sugiere control.